TC de tórax

Hallazgos:
Tráquea y bronquios principales de calibre conservado y permeables. Aorta y vasos supraaórticos permeables y de calibre normal. En comparación a examen previo persisen conglomerados adenopáticos en mediastino que impresionan de menor tamaño que en examen previo midiendo actualmente hasta 47 mm (previamente median 56 mm) con algunas áreas de necrosis central. La masa descrita en el segmento lingular impresiona de menor tamaño, midiendo actualmente 27 mm de diámetro mayor (previamente media 31 mm en el mismo eje). Leve aumento de la densidad pulmonar periférica, con vidrio esmerilado intralobulillar, sin cambios respecto a examen previo. No se observan condensaciones. Pequeño nódulo de 5 mm en el segmento anterior del lóbulo superior derecho, sin cambios. Cavidades cardíacas de tamaño normal, sin evidencias de derrame pericárdico. No se observa derrame pleural ni neumotórax. Adyacente a la masa lingular se observa una lesión lítica de la porción anterior del sexto arco costal, con mayor compromiso que en examen previo, asociado a leve engrosamiento pleural adyacente.

Impresión diagnóstica:
Control de masa pulmonar en segmento lingular, de menor tamaño que en examen previo. Adenopatías mediastínicas de menor tamaño que en examen previo. Lesión lítica costal izquierda.